Informe de TC de tórax
Hallazgos: Árbol tráqueo-bronquial principal permeable. No se identifican nódulos pulmonares de aspecto sospechoso. Leve engrosamiento bronquial difuso y secreciones traqueales. Tráquea con aumento del diámetro AP. No se identifican imágenes de condensación. Moderado enfisema centroacinar, más confluente hacia la región apical del campo pulmonar izquierdo, donde además se aprecia menor representación vascular. Granulomas calcificados bilaterales, algunos asociados a bandas parenquimatosas, de aspecto cicatricial. Opacidades reticulares subpleurales y bibasales, posiblemente por hipoventilación. Pericardio sin alteraciones. No se observa derrame pleural.. Corazón de tamaño normal, sin signos de sobrecarga ventricular derecha. Calcificaciones en vasos coronarios. Se identifican algunos defectos de llene no centrales en ramas segmentarias y subsegmentarias de la arteria pulmonar del campo pulmonar derecho, que comprometen los segmentos lateral y medial del lóbulo medio y el segmento basal posterior del LID, compatibles con trombos. Tronco de la arteria pulmonar dilatada, mide 35 mm. Aorta torácica de calibre normal en todos sus segmentos visualizados, con placas ateromatosas hipodensas, algunas parcialmente calcificadas, identificando a nivel de la aorta torácica descendente una pequeña placa ulcerada no asociada a cambios inflamatorios periaórticos. No se observa linfonodos mediastínicos aumentados de tamaño. Pequeña hernia hiatal por deslizamiento. Esqueleto torácico sin lesiones destructivas Aumento de tamaño del lóbulo tiroideo izquierdo a expensas de un gran nódulo de 29 mm.
Impresión: Tromboembolismo pulmonar de ramas segmentarias derechas y de aspecto no reciente, sin signos de sobrecarga ventricular derecha. Dilatación del tronco la arteria pulmonar, posiblemente en contexto de hipertensión pulmonar. Moderado enfisema centrolobulillar, de predominio en lóbulo superior izquierdo, con algunos signos sugerentes de bronquiolitis constrictiva. Ateromatosis aortocoronaria y de vasos supraaórticos, identificando algunas placas de aspecto ulcerado en el segmento torácico descendente. Hernia hiatal. Nódulo tiroideo izquierdo.